TC de tórax

Descripción de hallazgos:
Árbol traqueo-bronquial principal permeable. No se observan imágenes de condensación ni nódulos sospechosos mayores de 4 mm. Bandas atelectásicas en lóbulos inferiores y língula, asociado a discreto engrosamiento pleural, que ya eran visibles en estudio de abdomen del 2012 y no han variado significativamente. No se observa derrame pleural. Pericardio sin alteraciones. Corazón de tamaño normal. Calcificaciones en vasos coronarios. Grandes vasos mediastínicos de calibre y trayecto conservado. Algunas calcificaciones del arco aórtico y aorta descendente y de arteria subclavia derecha. No se observan adenopatías mediastínicas. Linfonodo retrotraqueal derecho de 6 mm. Esófago dilatado y ascenso de la unión gastroesofágica. Aumento de tamaño difuso de la glándula tiroides, con pequeño nódulo en el lóbulo tiroideo izquierdo de 7 mm. Secuelas de fractura del 4°, 9º y 10º arco costal izquierdos. Cambios degenerativos de columna dorsolumbar. No se observan lesiones infiltrativas evidentes.

Impresión diagnóstica:
Ateromatosis aortocoronaria y de vasos supraaórticos. Bocio. Hernia hiatal. Secuelas de fracturas costales izquierdas.